Informe de TC de tórax
Hallazgos: Se logra adecuado contraste de arteria pulmonar y sus ramas, no identificando defectos de llene sugerentes de trombo. Arteria pulmonar de calibre normal, a nivel del tronco mide 27 mm. Aorta de calibre y trayecto normal; como variante anatómica la arteria carótida izquierda se origina en el tronco braquio cefálico. Corazón de tamaño normal. Árbol tráqueo-bronquial principal permeable. Grandes vasos mediastínicos de trayecto y calibre normal. Atelectasia-condensación lingular y de segmentos basales de ambos lóbulos inferiores. Atelectasia basal derecha. Derrame pleural bilateral, mayor a izquierda. No se observa linfonodos mediastínicos mayores de 10 mm. Sonda enteral con extremo distal en abdomen. Vía venosa subclavia derecha, con extremo distal en vena cava superior.
Impresión: Examen sin evidencia de tromboembolismo pulmonar actual. Derrame pleura bilateral, leve a derecha y moderado a izquierda. Condensación atelectasica bilateral.